Informe de TC de tórax
Hallazgos: Vía aérea principal permeable. Engrosamiento difuso de las paredes bronquiales, presente en examen previo. No se observa focos de condensación ni derrame pleural. No se observa nódulos pulmonares sospechosos. Grandes vasos mediastínicos de calibre normal. Corazón de tamaño normal. No se observa derrame pericárdico. Linfonodos cervical inferior izquierdo de 15 mm, sin cambios respecto estudio previo. Linfonodos mediastínicos menores de 10 mm, destacando la presencia de algunos linfonodos paracardíaco derechos, el mayor de 9 mm en el eje menor, de leve mayor tamaño en examen previo. Linfonodos axilares de hasta 14 mm. Esqueleto torácico sin lesiones destructivas.
Impresión diagnóstica: Adenopatía cervical inferior izquierda sin cambios. Discreto aumento de tamaño de linfonodos mediastínicos respecto a estudio previo.